TC de tórax
Hallazgos: Aorta torácica de calibre y trayecto conservados en todos sus segmentos. Sin evidencias de disección ni hematomas. Ateromatosis cálcica aortica leve. Tronco celiaco, arterias mesentéricas y renales permeables, sin estenosis significativa en los segmentos evaluables. No se observan defectos de llene en el árbol arterial pulmonar compatibles con trombos ni evidencias de sangrado. Tronco de la arteria pulmonar de 22 mm de diámetro. Corazón de tamaño normal. Calcificaciones en arterias coronarias. Leve derrame pericárdico. No se identifica neumotórax. Derrame pleural bilateral moderado a izquierda, leve a derecha. Linfonodos mediastínicos de tamaño habitual. Árbol traqueo-bronquial principal permeable. No se observa imágenes de condensación ni nódulos mayores de 6 mm. Atelectasia casi total del LII, segmentaria de la língula y subsegmentarias de los segmentos posteriores del LID. Esqueleto torácico sin lesiones destructivas. Dispositivo desfibrilador en hemitorax superior izquierdo asociado a leve enfisema subcutáneo y aumento de atenuación del tejido adiposo adyacente, probablemente en contexto postquirúrgico reciente, con sonda marcapaso en aurícula y ventrículo derechos. Alambres de esternotomia continuos. cambios postquirúrgicos de cirugía de revascularización miocárdica. Calcificación difusa de la pared vesicular. Dilatación de la vía biliar intra y extrahepática hasta 10 mm, afinándose hacia distal sin factor obstructivo evidente.
Impresión diagnóstica: Derrame pleural bilateral moderado a izquierda, leve a derecha. Atelectasias en el LII, língula y en el LID. Leve derrame pericárdico. Ateromatosis aorto-coronaria. Vesícula en porcelana Dilatación de la vía biliar intra y extrahepática, sin factor obstructivo evidente.